Tomografía computada de tórax

Hallazgos:
Árbol tráqueo-bronquial principal permeable. Grandes vasos mediastínicos de trayecto y calibre normal. Tronco de arteria pulmonar de calibre normal, mide 28mm. Pulmones bien insuflados, sin imágenes de condensación. Nódulo del segmento apicoposterior izquierdo del LSI y nódulos paracisurales del segmento superior del LII, menores de 3mm, sin cambios respecto a examen previo. Actualmente no se visualiza nódulo en el segmento anterior del LSI, descrito en examen previo. No se observa derrame pleural. No se observa linfonodos mediastínicos aumentados de tamaño. Corazón de tamaño normal.

Impresión:
Nodulos pulmonares izquierdos, con regresion de uno de ellos y los restantes sin cambios.